Tomografía computada de tórax
Antecedentes: Neoplasia anal.
Hallazgos: Tráquea y bronquios permeables. No se observan focos de condensación ni nódulos mayores de 4 mm. No se observa derrame pleural. Corazón y grandes vasos normales. Linfonodos hiliares y mediastínicos sin alteraciones. Estructura ósea sin lesiones.
Impresión: Examen sin hallazgos sugerentes de diseminación en el tórax.